Tomografía computada de tórax

Hallazgos:
Traquea y bronquios principales permeables. Algunas secreciones en el bronquio para la língula y el bronquio para el segmento superior del lóbulo inferior izquierdo. No se observan imágenes de condensación. Pequeños nódulos pulmonares bilaterales menores de 3 mm. No se observa derrame pleural. Corazón de tamaño normal. No se observa derrame pericárdico. Grandes vasos mediastínicos de calibre y trayecto conservados, con elongación y finas calcificaciones parietales aórticas y en troncos supraaórticos. No se observan linfonodos mediastínicos aumentados de tamaño. No se observan lesiones destructivas del esqueleto óseo torácico. Foco de enostosis humeral izquierdo.

Impresión diagnóstica:
Examen sin hallazgos significativos.